Tomografía computada de tórax
Hallazgos: Vía aérea principal permeable. Moderado derrame pleural bilateral, sin signos de organización en este estudio no contrastado. El derrame determina atelectasia de gran parte de los lóbulos inferiores, especialmente a izquierda. Leve enfisema pulmonar. Discreto engrosamiento septal liso pulmonar bilateral. Pequeño nódulo subpleural de 3 mm en el lóbulo superior izquierdo, de aspecto no agresivo. Grandes vasos mediastínicos de calibre conservado. Corazón de tamaño normal. No se observa derrame pericárdico. Catéter central izquierdo con extremo distal en vena cava superior. No se observa adenopatías mediastínicas. Esqueleto torácico sin lesiones destructivas. Signos de edema del tejido adiposo subcutáneo de la pared torácica.
Impresión: Moderado derrame pleural bilateral. Leve enfisema pulmonar. Algunos signos de edema pulmonar.